TC de tórax

Descripción de hallazgos:
Árbol traqueo bronquial principal permeable. Como variante, se observa un bronquio cardiaco, asociado a un pequeño lóbulo accesorio en la región medial del lóbulo inferior derecho. Pulmones sin imágenes de condensación ni nódulos sospechosos. Superficie pleural y pericardio sin alteraciones. Corazón de tamaño normal. Grandes vasos mediastínicos de trayecto y calibre normales. Tronco de la arteria pulmonar mide 24 mm. Calcificaciones parietales aórticas. No se observan linfonodos mediastínicos aumentados de tamaño. Esqueleto torácico sin lesiones.

Impresión:
Bronquio cardiaco asociado a pequeño lóbulo accesorio derecho. Ateromatosis aórtica.